Tomografía computada de tórax

Descripción de hallazgos:
Se obtuvo buena representación del tronco y las ramas de la arteria pulmonar. Defectos de llenado a nivel de arterias segmentarias de lóbulos inferior, medio y superior del pulmón derecho , y de las ramas segmentarias y subsegmentarias basales del pulmon izquierdo, lingala y segmento apicosuperior izquierdo compatible con TEP. Calibre del tronco de la arteria pulmonar alcanza 2,8 cm. La relación entre el diámetro del ventrículo derecho y el ventrículo izquierdo es menor a 1. No se observa derrame pericárdico ni derrame pleural. A nivel del parénquima pulmonar no observo focos de condensación. El calibre de las arterias bronquiales se encuentra dentro de lo normal.

Impresión:
TEP de ramas segmentarias y subsegmentarias bilaterales.